Tomografía computada de tórax
Hallazgos: Árbol traqueo-bronquial principal permeable. Moderado enfisema centroacinar y paraseptal con compromiso predominante de lóbulos superiores, de similar cuantía. Múltiples nódulos sólidos de hasta 6 mm, algunos calcificados, con compromiso del parénquima y superficies pleurales con mayor compromiso de lóbulos superiores y segmentos superiores de los lóbulos inferiores. Hacia los lóbulos superiores algunos tienden a agruparse. No han aparecido nódulos pulmonares de aspecto sospechoso. Disminución del compromiso en vidrio esmerilado del lóbulo inferior derecho, presente en examen previo. Atelectasias bibasales. Pericardio sin alteraciones. No se observa derrame pleural. Corazón de tamaño normal. Calcificaciones coronarias. Tronco de la arteria pulmonar mide 29 mm. Restantes grandes vasos mediastínicos de trayecto y calibre normales. Placas calcificadas aórticas y en vasos supraaórticos. Persistencia la adenopatía subcarinal de 14 mm, con algunas calcificaciones. También se observan otras linfonodos en mediastino, con calcificación, menores de 10 mm. Persisten algunos linfonodos hiliares de hasta 10 mm. Esqueleto torácico sin lesiones traumáticas ni infiltrativas evidentes.
Impresión diagnóstica: Múltiples nódulos pulmonares de predominio en lóbulos superiores, y adenopatías sin cambios, que impresionan en el contexto de una silicosis. Enfisema pulmonar. Ateromatosis aorto-coronaria y de vasos supraaórticos.